TC de tórax
Descripción de hallazgos: Vía aérea principal permeable. No se observa imágenes de condensación. Opacidad pulmonar focal de 6 mm, de límites poco definidos, ubicada en la periferia del segmento apical del lóbulo superior derecho. Imagen quística de 8 mm en el segmento basal posterior del lóbulo inferior derecho. No se observa derrame pleural. Grandes vasos mediastínicos de calibre conservado con placas de ateroma parietales aórticas y en troncos supraaórticos, hipodensas y de superficie irregular en aorta descendente. Corazón aumentado de tamaño. Calcificaciones en planos valvulares aórtico y mitral. Leve derrame pericárdico. Linfonodos paratraqueales inferiores derechos de hasta 10 mm e hiliares derechos de hasta 8 mm. Pequeña hernia diafragmática posterior izquierda con contenido adiposo.
Impresión: Opacidad pulmonar focal derecha de naturaleza indeterminada. Linfonodos mediastinicos e hiliares derechos levemente aumentados de tamaño. Ateromatosis cálcica aórtica y de troncos supraaórticos, con placas de aspecto vulnerable en aorta descendente. Leve derrame pericárdico.